TC de tórax

Hallazgos:
Fibrosis retroperitoneal. Hallazgos. Vía aérea principal permeable. No se observa focos de condensación ni nódulos de carácter sospechoso. Superficie pleural lisa, sin derrame. Grandes vasos mediastínicos permeables y de calibre normal. Placas de ateroma predominantemente hipodensas en el arco aórtico y aorta descendente, algunas de superficie irregular. Origen de troncos supraaórticos y arterias coronarias permeables, sin estenosis. Corazón de tamaño normal, no se observa derrame pericárdico. Muy pequeña hernia hiatal por deslizamiento. Persiste nódulo paracardíaco derecho de 18 x 15 mm, de similar tamaño y morfología que en examen de marzo de 2019. Mediastino sin lesiones. No se observa lesiones óseas de carácter agresivo. Posible secuela traumática del sexto arco costal anterior derecho.

Impresión:
Nódulo sólido paracardíaco derecho, sin cambios. Ateromatosis aórtica. Pequeña hernia hiatal.